Informe de TC de tórax
Hallazgos: Árbol traqueo-bronquial principal permeable. Algunas bronquiectasias cilíndricas en lóbulos inferiores. No se observa focos de condensación ni nódulos pulmonares mayores de 5 mm. Atelectasia del segmento basal anteromedial del lóbulo inferior izquierdo. Superficie pleural y pericárdica sin alteraciones. Mínima cantidad líquido pericárdico. Corazón de tamaño normal. El tronco de la arteria pulmonar mide 20 mm. Grandes vasos mediastínicos de calibre y trayecto normales. Adenopatías prevasculares izquierdas y paracardíaca izquierda han aumentado de tamaño, miden actualmente hasta 17 y 14 mm, respectivamente (previo 14 y 10 mm) y han aparecido nuevas adenopatías en la cadena mamaria interna izquierda, la mayor de ellas de 12 mm, con centro hipodenso.. Sin cambios las adenopatías cervicales inferiores izquierdas de hasta 15 mm. En el esqueleto axial no se observan lesiones traumáticas ni destructivas. Reservorio de quimioterapia pectoral izquierdo con extremo de catéter en vena innominada.
Impresión: Control Ca de ovario con progresión del tamaño de las adenopatías mediastínicas y aparición de adenopatías en la cadena mamaria interna izquierda. Bronquiectasias de lóbulos inferiores.